Informe de TC de tórax
Descripción de hallazgos: Examen limitado por artefacto de movimiento respiratorio, que disminuye la calidad del examen. Árbol traqueo-bronquial principal permeable, con leve engrosamiento difuso. Nódulo sólido de 28 mm en segmento anterior del LSD, que contacta y retrae la pleura parietal, de márgenes polilobulados, con broncograma aéreo. Se observa otros 2 nódulos sólidos de 7 mm en el segmento basal lateral del LII y otro de 14 mm en segmento superior del LID que contacta la pleura mediastínica. Enfisema centrolobulillar y paraseptal de predominio en lóbulos superiores. Bronquiectasias y bronquiolectasias por tracción asociadas a tenue vidrio esmerilado y focos de panalización, que predominan en los lóbulos inferiores y en algunas regiones se mezclan con áreas de enfisema paraseptal. Grandes vasos mediastínicos de trayecto y calibre conservado. Ateromatosis aórtica y de vasos supraaórticos. No observo derrame pleural. Pericardio sin alteraciones. Corazón de tamaño normal. Adenopatía paratraqueal inferior izquierda de 10 mm y una prevascular derecha de 9mm, inespecíficas, no observo otros linfonodos mediastínicos aumentados de tamaño. Esqueleto torácico sin lesiones de carácter agresivo. Pequeña hernia hiatal por deslizamiento.
Impresión diagnóstica: Nódulo pulmonar derecho de aspecto sospechoso y otros dos nódulos de aspecto indeterminado. Enfisema y enfermedad pulmonar intersticial difusa con fibrosis. Pequeñas adenopatías mediastínicas Ateromatosis aórtica y vasos supraaórticos.